Tomografía computada de tórax

Hallazgos:
Árbol tráqueo-bronquial principal permeable. Pulmones bien insuflados, sin imágenes de condensación. Nódulo pulmonar en el segmento lateral del lóbulo medio, mide 5 mm. No se observa derrame pleural. No se observa linfonodos mediastínicos aumentados de tamaño. Corazón aumentado de tamaño. Derrame pericardico laminar. Aorta elongada con calcificaciones parietales a nivel del cayado. Arteria subclavia derecha aberrante. Cuatro nódulos subcutáneos calcificados.

Impresión:
Nódulo pulmonar de aspecto indeterminado. Ateromatosis aórtica.